Informe de TC de tórax
Descripción de hallazgos: Pulmones hipoinsuflados. Bandas atelectásicas en ambos lóbulos superiores e inferiores, asociadas a areas de atenuación en vidrio esmerilado, posiblemente manifestación de hipoinsuflación. Corazón aumentado de tamaño. Pericardio sin alteraciones. Grandes vasos mediastínicos de trayecto y calibre conservado. Vías venosas centrales yugular izquierda con extremo distal en la vena innominada, yugular derecha con extremo distal en la aurícula derecha y subclavia derecha con extremo distal en la vena cava superior. No se identifica linfonodos mediastínicos aumentados de tamaño. Esqueleto torácico sin alteraciones. Sonda enteral con extremo distal en la unión esófago-gástrica.
Impresión: Hipoinsuflación pulmonar, con atelectasias en ambos lóbulos superiores e inferiores. Leve derrame pleural bilateral mayor a derecha.